Hallazgos:
Árbol tráqueo-bronquial principal permeable. Grandes vasos mediastínicos de trayecto y calibre normal. Pulmones bien insuflados, sin sombras de condensación ni nódulos. No se observa derrame pleural. No se observa linfonodos mediastínicos aumentados de tamaño. Corazón de tamaño normal. Reservorio subcutáneo en pared torácica superior izquierda, extremo distal de catéter en vena cava superior.

Impresión:
Examen sin hallazgos patológicos.